Informe de TC de tórax

Hallazgos:
Árbol traqueo bronquial principal permeable. Engrosamiento bronquial difuso. Nódulos pulmonares bilaterales (al menos 16) sólidos y subsólidos distribuidos en forma aleatoria, de predominio periférico, varios de contornos irregulares y bordes espiculados, que comprometen todos los lóbulos. El de mayor tamaño mide 14 mm y se encuentra en el segmento basal del LID. Engrosamiento del intersticio axial septal interlobulillar bilateral, mayor en el lóbulo inferior derecho. Imágenes alveolares periféricas en el segmento anterior del lóbulo superior derecho y medial del lóbulo medio, con morfología de atelectasias redondas. Derrame pleural derecho moderado con densidad líquida, sin signos de loculación. Aorta y tronco de de la arteria pulmonar de calibre conservado. Placas de ateroma cálcicas y no cálcicas mínimas en la aorta descendente. Vena yugular izquierda disminuida de calibre, con desarrollo de algunas colaterales venosas, compatible con trombosis crónica. Corazón de tamaño normal, sin derrame pericárdico. Adenopatía subaórtica de 11 mm, paratraqueales inferiores bilaterales, retrocrural derecha e hiliares izquierdas. Adenopatías y tejido con densidad partes blandas hiliar derecha, con extensión a la primera porción de las estructuras broncovasculares del pulmón derecho. Nódulos tiroideos hipodensos bilaterales, de hasta 9 mm. Reservorio de quimioterapia hemitórax izquierdo con extremo distal en tronco venoso braquiocefálico izquierdo. Lesión lítica en el cuerpo vertebral de T12, de aspecto agresivo, con leve pérdida del alineamiento del muro posterior vertebral y compromiso de los elementos posteriores. Pequeño nódulo vascularizado a 6 mm en el plano muscular pectoral derecho, inespecífico. Colección líquida de laminar de 6 mm de espesor en el plano muscular pectoral lateral derecho de aspecto residual.

Impresión diagnóstica:
Nódulos pulmonares bilaterales que pueden corresponder a diseminación secundaria. Adenopatías hiliares y mediastínicas. Engrosamiento intersticial bilateral, que, puede corresponder a edema o linfangitis carcinomatosa. Tejido de partes blandas hiliar derecho, que puede ser neoplásico o residual de tratamiento. Derrame pleural moderado derecho. Lesión lítica en T12, de aspecto agresivo. Nódulos tiroideos.